Informe de TC de tórax
Hallazgos: Nódulo de 6 mm. en el segmento superior del lóbulo inferior derecho. Pequeño nódulo de 3 mm. en el segmento posterior del lóbulo inferior derecho. No se observan otros nódulos, focos de condensación ni derrame pleural. Superficies pleurales normales. Grandes vasos de configuración y calibre conservado. Corazón de tamaño normal. No se observa linfonodos hiliares o mediastínicos aumentados de tamaño. Lesión focal hepática de 1,6 cm. en el lóbulo derecho. Glándulas suprarrenales normales.
Impresión diagnóstica: Pequeños nódulos pulmonares en lóbulo inferior derecho de aspecto tomográfico indeterminado. Lesión focal hepática.